Hallazgos: Tubo endotraqueal con extremo distal situado por sobre el nivel de las clavículas. Árbol traqueobronquial principal permeable. Múltiples focos de condensación bilaterales, de distribución en parche, con mayor compromiso de los lóbulos inferiores. Densidades nodulares centrolobulillares bilaterales, mayores en lóbulos superiores. Engrosamiento septal y del intersticio axial bilateral, mayor a derecha. Derrame pleural laminar derecho. No se observa neumotórax. Grandes vasos mediastínicos de calibre normal. Placas de ateroma calcificado en arterias coronarias y en aorta descendente. Linfonodos mediastínicos paratraqueales superiores e inferiores bilaterales, prevasculares, subaórticos y subcarinales de hasta 12 mm. Corazón de tamaño normal. Múltiples lesiones osteolíticas y escleróticas en el esqueleto torácico. Vía venosa subclavia derecha con extremo distal en vena cava superior. Sonda nasoenteral con extremo distal situado en fondo gástrico. Contenido hiperdenso en vesícula biliar, que puede corresponder a barro biliar.
Impresión: Hallazgos compatibles con neumonía multifocal. Compromiso intersticial pulmonar bilateral, posiblemente por edema. Linfonodos mediastínicos levemente aumentados de tamaño. Alteración difusa del esqueleto torácico, que podría estar en contexto de mieloma o implantes secundarios. Ateromatosis cálcica aórtica y de arterias coronarias.